TC de tórax

Hallazgos:
Árbol traqueo-bronquial principal permeable. Pulmones adecuadamente insuflados. Se observa una pequeña área focal de vidrio esmerilado en el segmento basal anterior derecho. Nódulo pulmonar izquierdo adyacente a la pared torácica de la cisura mayor que de 8 mm, de contorno lobulado (imagen 77), que estaba presente en estudio anterior no presenta variaciones. Pequeño nódulo subpleural derecho (imagen 154), , sin cambios. Superficies pleurales y pericardio sin alteraciones. Corazón de tamaño normal. Ateromatosis calcificada de arterias coronarias. Grandes vasos mediastínicos de trayecto y calibre normales. No se observan linfonodos mediastínicos aumentados de tamaño. Espondilosis dorsal, resto del esqueleto torácico sin lesiones. Tiroides aumentada de tamaño globalmente.

Impresión:
Nódulo pulmonar superior izquierdo de naturaleza indeterminada, sin cambios al comparar con estudio previo.